Tomografía computada de tórax
Hallazgos: Se logra adecuado contraste a nivel de arteria pulmonar y ramas segmentarias. No se observan defectos de llene sugerentes de trombos. Arteria pulmonar a nivel de la bifurcación de calibre normal, mide 25 mm. Cámaras cardiacas de tamaño aumentado con crecimiento de aurícula izquierda. No hay desviación de septo y la relación VD/VI menor a 1. Árbol tráqueo-bronquial principal permeable. Grandes vasos mediastínicos de trayecto y calibre normal. Placas de ateroma calcificadas en el botón aórtico. Pulmones sin imágenes de condensación ni nódulos. Derrame pleural derecho con un componente de aspecto nodular en la cisura menor. Se asocia a atelectasia subsegmentaria adyacente. No se observa linfonodos mediastínicos aumentados de tamaño.
Impresión: Examen negativo para tromboembolismo pulmonar. Derrame pleural derecho. con un componente de aspecto nodular en la cisura menor, que se sugiere controlar Cardiomegalia.